Tomografía computada de tórax

Hallazgos:
Árbol traqueo bronquial principal permeable. No se observan nódulos pulmonares ni zonas de condensación. Pequeña atelectasia pasiva del lóbulo inferior derecho, secundario a derrame pleural bilateral, moderado a derecha y leve a izquierda. Silueta cardíaca de tamaño normal, con suturas metálicas de revascularización. No se observa derrame pericárdico. No se observan linfonodos mediastínicos aumentados de tamaño, ni alteración de la atenuación del tejido adiposo mediastinico Grandes vasos de morfología y trayecto habitual, cayado aórtico con algunas calcificaciones parietales. Suturas metálicas esternales continuas.

Impresión:
Derrame pleural bilateral moderado a derecha y leve a izquierda. Examen sin hallazgos sugerentes de mediastinitis.